Tomografía computada de tórax

Hallazgos:
Vía aérea principal permeable. Engrosamiento bilateral de las paredes bronquiales. No se observa imágenes de condensación. Enfisema pulmonar paraseptal y centrolobulillar en los lóbulos superiores. No se observa derrame pleural ni neumotórax. Pequeños focos de engrosamiento pleural apicales bilaterales. Grandes vasos mediastínicos de calibre conservado. Corazón de tamaño normal. Mínimo engrosamiento pericárdico. Linfonodos mediastínicos de tamaño normal.

Impresión diagnóstica:
Enfisema pulmonar. Examen sin evidencias de enfermedad pulmonar difusa.